Informe de TC de tórax

Hallazgos:
Árbol tráqueo-bronquial principal permeable. Grandes vasos mediastínicos de trayecto y calibre normales. No se observa focos de condensación. Dos nódulos de 2 y 3 mm en el segmento posterior del lóbulo superior derecho. Nódulo de 4 mm en el segmento lingular inferior no visible en examen previo Nódulos paracisurales derechos de hasta 3 mm. No se observa derrame pleural. Linfonodos mediastínicos prevasculares con centro hipodenso y paratraqueales derechos de hasta 19 mm sin cambios al comparar con examen previo. Corazón de tamaño normal.

Impresión:
Nódulos pulmonares bilaterales de naturaleza indeterminada. Adenopatías mediastínicas sin cambios al comparar con estudio anterior.